TOMOGRAFÍA COMPUTADA DE TÓRAX
HALLAZGOS: Árbol traqueo bronquial principal permeable. Parénquima pulmonar de estructura conservada, sin foco de condensación ni nódulos pulmonares mayores a 3 mm. Superficies pleurales sin alteraciones. Grandes vasos mediastínicos de calibre normal. Corazón de tamaño normal. Pericardio sin alteraciones. No se observan linfonodos mediastínicos mayores a 10 mm. Esqueleto torácico sin alteraciones.
IMPRESIÓN DIAGNÓSTICA: Examen sin hallazgos de significado patológico.